Informe de TC de tórax
Descripción de hallazgos: Árbol tráqueo-bronquial principal permeable. Grandes vasos mediastínicos de trayecto y calibre normales, con algunas placas de ateroma calcificadas parietales aórticas. Leve neumotórax derecho de menor cuantía que en examen previo. No se observa neumotórax a izquierda. Moderado derrame pleural bilateral, mayor a derecha, donde ha aumentado significativamente respecto a examen previo, es de baja densidad, con algunos contornos convexos. A izquierda presenta signos de loculación y no muestra variaciones significativas de tamaño. Focos de condensación bibasales de aspecto atelectásico, a derecha de mayor tamaño que en examen previo. No se observa linfonodos mediastínicos aumentados de tamaño. Corazón de tamaño normal. Aumento de volumen de los tejidos periarticulares esternoclaviculares derechos sin variaciones significativas. No se observa colecciones líquidas de la pared torácica. Leve aumento de densidad del tejido adiposo adyacente al 5to y 6to arcos costales izquierdos. Pequeños nódulos hipodenso tiroideos bilaterales sin cambios.
Impresión: Moderado derrame pleural derecho de mayor tamaño que en examen previo asociado a condensación atelectásica de los segmentos basales. Derrame pleural izquierdo con signos de loculación, sin cambios. Leve neumotórax derecho de menor cuantía que en examen previo. Cambios inflamatorios esternoclaviculares derechos sin variaciones. Pequeños nódulos tiroideos bilaterales.